TC de tórax
Hallazgos: Arbol traqueobronquial principal permeable. Engrosamiento bronquial bilateral hasta el nivel subsegmentario visible. Pequeño foco de relleno alveolar peribronquial en el lóbulo superior derecho. Pequeños nódulos pulmonares perféricos, centrolobulillares, más numerosos en el LII, algunos con morfología de árbol en brote. Grandes vasos mediastínicos de calibre y trayecto conservado. Atelectasia parcial de la língula. Bandas atelectásicas bibasales No se observa derrame pleural Adenopatía paratraqueal izquierda aislada. Ganglios calcificados mediastínicos e hiliares izquierdas. Tamaño cardíaco normal. Leve derrame pericárdico. Placas calcificadas en la aorta torácica y en las arterias coronarias No se visualizan lesiones óseas torácicas traumáticas o destructivas.
Impresión diagnóstica: Signos inflamatorios bronquiales y de bronquiolitis infecciosa. Pequeño foco de condensación en el LSD. Atelectasia parcial del segmento lingular Ateromatosis calcificada aórtica y arterias coronarias.